TC de tórax

Antecedentes clínicos:
Disnea en estudio, descartar tromboembolismo pulmonar, cáncer de colon, linfangitis carcinomatosa. Se compara con tomografía computada tórax reciente del 6 de octubre de 2017.

Hallazgos:
Adecuado contraste de la arteria pulmonar y sus ramas principales. No se observa defectos de llene sugerentes de trombos. Tronco arterial pulmonar de calibre normal. Cámaras cardíacas aumentadas de tamaño forma global. El compromiso pulmonar descrito en examen previo no muestra variaciones. Estructuras del mediastino sin cambios.

Impresión diagnóstica:
Sin evidencia de tromboembolismo pulmonar